Tomografía computada de tórax

Descripción de hallazgos:
Vía aérea principal permeable. No se observan condensaciones. Los pequeños nódulos bilaterales pulmonares que se controlan no han variado en número ni tamaño. Tampoco se observa derrame pleural. Aumento difuso de tamaño de la glándula tiroides. Grandes vasos mediastínicos permeables y de calibre normal. Presencia de tejido tímico en mediastino anterior, posiblemente por hiperplasia. Corazón de tamaño normal, no se observa derrame pericárdico. No se identificaron adenopatías y lesiones óseas.

Impresión diagnóstica:
Estabilidad de los pequeños nódulos pulmonares bilaterales. Bocio difuso.